INFORME DE TC DE TÓRAX

HALLAZGOS:
Árbol traqueo-bronquial principal permeable. 3 Nódulos sólidos en el segmento superior del LID, uno paracisural de 4.5 mm (IM66), otro de 4.5 mm (IM95) y uno de 5 mm (IM92). Opacidad nodular triangular en el LM de aspecto benigno. Atelectasias subsegmentarias bibasales. Superficies pleurales y pericardio sin alteraciones. Corazón de tamaño normal. Leve cantidad de líquido pericárdico. Grandes vasos mediastínicos de trayecto y calibre normales. El tronco de la arteria pulmonar mide 24 mm. No se observan linfonodos mediastínicos aumentados de tamaño. Esqueleto torácico sin lesiones. Nódulo tiroideo izquierdo de 6.5 mm.

IMPRESIÓN:
Pequeños nódulos pulmonares de aspecto indeterminado. Nódulo tiroideo izquierdo.